Informe de TC de tórax

Hallazgos:
Árbol traqueo-bronquial principal permeable. Pulmones insuflados normalmente, no se observan condensaciones pulmonares. Pequeño nódulo con atenuación en vidrio esmerilado en el LSD de 5 mm. Superficies pleurales y pericardio sin alteraciones. Arteria pulmonar aumentada de diámetro 31 mm. Arteria segmentaria de leve mayor calibre que bronquios componente. Aorta torácica de calibre conservado. Corazón de tamaño normal. Leve ateromatosis aortica. Adenopatía de 10 mm pre-vascular, resto de linfonodos mediastinos menores de 10 mm. Espondilosis dorsal, resto del esqueleto torácico sin lesiones.

Impresión:
Aumento de calibre de la arteria pulmonar que puede estar en contexto de hipertensión pulmonar.